Tomografía computada de tórax

Hallazgos:
Enfermedad pulmonar difusa caracterizado por densidades reticulares finas, bronquiolectasias por tracción y algunos quistes subpleurales en el seno costofrénico posterior izquierdo, con predominio periférico y basal en ambos pulmones. No presenta cambios significativos con respecto a exámenes previos. Escasos lobulillos hiperlúcidos hacia los lóbulos inferiores. Ganglios calcificados en ubicación paratraqueal inferior. Arteria pulmonar aumentada de calibre, mide 32 mm. Aorta torácica de calibre normal con calcificaciones parietales en el arco. No observo derrame pleural ni pericárdico. Corazón de tamaño normal. Calcificaciones en arterias coronarias. Fracturas de aspecto antiguo de arcos costales anteriores derechos.

Impresión:
Enfermedad pulmonar difusa fibrosante con patrón de posible UIP, sin cambios. Ateromatosis calcica aortica y coronaria